INFORME DE TC DE TÓRAX

HALLAZGOS:
Tráquea y bronquios principales permeables. No se observa focos de condensación. Opacidades en vidrio esmerilado periféricas en los lóbulos inferiores, simétricas, sin bronquiectasias por tracción ni panalización. Quistes pulmonares bilaterales de pared fina peribroncovasculares, que varían entre los 7 y 18 mm, de predominio en las bases, varios con calcificaciones en la pared y en los septos. Nódulos sólidos de contornos lisos de 5 mm localizados en los segmentos superior y basal posterior del lóbulo inferior derecho (Imágenes 149 y 219). no se observa nódulos de morfología sospechosa. Cisura accesoria en el lóbulo superior izquierdo, como variante anatómica. No se observa derrame pleural. Corazón de tamaño normal. Densas calcificaciones en el pericardio, a la altura del surco auriculoventricular por anterior y posterior. Grandes vasos mediastínicos de calibre conservado. No se observa linfonodos mediastínicos mayores a 10 mm. Sin lesiones óseas de carácter agresivo.

IMPRESIÓN DIAGNÓSTICA:
Los hallazgos descritos en el parénquima pulmonar son sugerentes de neumonía intersticial linfoide (LIP), dado el antecedente clínico. La presencia de quistes con calcificaciones puede traducir amiloidosis asociada. Calcificación pericárdica, pudiera estar en contexto de pericarditis constrictiva.